Informe de TC de tórax
Descripción de hallazgos: Tráquea y bronquios principales permeables de calibre normal. Pulmones bien insuflados, sin imágenes de condensación, nódulos ni signos de compromiso intersticial. En el mediastino no se evidencia adenopatías, el corazón y los grandes vasos son de calibre normal, hay remanente de tejido tímico de tamaño normal para la edad. Pericardio fino, sin derrame. No observo derrame pleural. En cuadrantes internos de la mama izquierda se observa una imagen nodular de aproximadamente 17 mm.
Impresión: Sin hallazgos de significado patológico a nivel intratorácico, nódulo mamario izquierdo que se sugiere caracterizar con ultrasonido.